INFORME DE TC DE TÓRAX

HALLAZGOS:
Árbol tráqueo-bronquial principal permeable. No se observa imágenes de condensación ni nódulos sospechosos. Superficies pleurales sin alteraciones. No se observa derrame. Corazón de tamaño normal. Pericardio sin alteraciones. Grandes vasos mediastínicos de calibre y trayecto normal. El tronco de la arteria pulmonar mide 24 mm. No se observa linfonodos mediastínicos, supraclaviculares ni axilares aumentados de tamaño. Cambios degenerativos en columna dorsal. No se observa lesiones óseas destructivas.

IMPRESIÓN:
Sin signos de diseminación intratorácica de su patología de base.